TC de tórax
Descripción de hallazgos: Árbol traqueo-bronquial principal permeable. Tubo traqueal con extremo distal a 22 mm de la carina. Atelectasias bibasales, con bronquios permeables. Enfisema centrolobulillar aislado. Derrame pleural bilateral, laminar. No se observa derrame pericárdico. Corazón de tamaño aumentado. Ateromatosis cálcica de arterias coronarias. Tronco de la arteria pulmonar de calibre aumentado, mide 34 mm. Dilatación de la aorta ascendente, mide 51 mm. Ateromatosis arco aórtico, aorta descendente y troncos supraaórticos. Calcificaciones en el plano valvular aórtico. Catéter venoso central derecho con extremo distal en tronco venoso braquiocefálico derecho. No se observan adenopatías mediastínicas. Esqueleto torácico sin lesiones traumáticas ni destructivas. Sonda enteral avanzada en estómago.
Impresión diagnóstica: Derrame pleural bilateral, laminar. Enfisema pulmonar aislado. Dilatación de la aorta torácica ascendente. Cardiomegalia. Dilatación del tronco de la arteria pulmonar, lo que puede estar en contexto de hipertensión pulmonar. Ateromatosis cálcica aortocoronaria y troncos supraaórticos.